Hallazgos: Arbol tráqueo bronquial principal permeable. Pulmones adecuadamente insuflados, no se observan imágenes de condensación. Enfisema paraseptal y centro acinar bilateral predominantemente de lóbulos superiores mayor a derecha. Nódulos pulmonares sólidos bilaterales menores de 4 mm., sin cambios respecto a estudio previo. Superficies pleurales y pericardio sin alteraciones. Corazón de tamaño normal. Grandes vasos mediastínicos de trayecto y calibre normales. Placas de ateroma en la pared aórtica. Linfonodos peri-esofágicos de hasta 4 mm., sin cambios. No se observa linfonodos mediastínicos aumentados de tamaño. Pequeñas hernias diafragmáticas bilaterales posteriores con contenido adiposo. Esqueleto óseo torácico sin lesiones de carácter agresivo. Nódulo suprarrenal izquierdo de 20 mm., sin cambios.
Impresión diagnóstica: Pequeños nódulos pulmonares estables en tamaño. Enfisema pulmonar. Ateromatosis aórtica. Nódulo suprarrenal izquierdo estable en tamaño.